Informe de TC de tórax
Hallazgos: Árbol traqueo bronquial principal permeable. Pulmones bien insuflados. En comparación a estudio previo han disminuido las áreas de relleno alveolar periféricas y las atelectasias de lóbulos inferiores, persistiendo una banda atelectásica basal izquierda. No se observa derrame pleural ni neumotórax. No se observan nódulos pulmonares. Grandes vasos mediastínicos de trayecto y calibre normales. Se mantienen linfonodos paratraqueales superiores e inferiores derechos y pre vasculares de hasta 10 mm, sin mayores cambios respecto a estudio previo. Corazón de tamaño normal. Implantes mamarios bilaterales.
Impresión: Banda atelectásica del lóbulo inferior izquierda. Linfonodos mediastínicos sin cambios respecto a examen previo.